Hallazgos:
Examen con buena opacificación de la arteria pulmonar y sus ramas. Marcado artefacto de movimiento que limita el examen. No se observan defectos de llene en el árbol arterial pulmonar compatibles con trombos. Tronco arteria pulmonar de 29 mm de diámetro. Cámaras cardíacas de tamaño conservado, con relación VD/VI menor a 1. Grandes vasos mediastínicos sin alteraciones. Placas parietales calcificadas en el arco aórtico y en la aorta descendente. No se observan linfonodos mediastínicos aumentados de tamaño. Superficies pleurales y pericardio sin alteraciones. Vía aérea central permeable. No se observan focos de condensación. Nódulo sólido de 5 mm en el segmento superior del lóbulo inferior izquierdo (imagen 112, serie 2), parcialmente caracterizable por artefacto de movimiento descrito. Esqueleto torácico sin lesiones destructivas evidentes.

Impresión:
Examen sin evidencias de tromboembolismo pulmonar. Nódulo pulmonar izquierdo, de naturaleza indeterminada. Ateromatosis aórtica.